DESCRIPCIÓN DE HALLAZGOS: Árbol tráqueo-bronquial principal permeable. Se observan septos engrosados y engrosamiento de intersticio axial, asociado a algunas opacidades en vidrio esmerilado bilaterales. Además, se observa pequeños focos de relleno alveolar basales derechos y en la periferia del segmento medial del lóbulo medio y algunas bandas atelectásicas bibasales. No se observa derrame pleural. Corazón de tamaño conservado, con algunas calcificaciones coronarias. No se observa derrame pericárdico. Grandes vasos mediastínicos de trayecto y calibre normal. Se observan algunas calcificaciones parietales aórticas. Algunos linfonodos mediastínicos menores de 10 mm de diámetro menor. Linfonodo hiliar derecho de 11 mm. No se observan lesiones óseas destructivas. Componente protésico de la cabeza humeral izquierda que produce artefacto metálico.
IMPRESIÓN: Signos de edema intersticial. Pequeños focos de relleno alveolar derechos. Adenopatía hiliar derecha, inespecífica.